Informe de TC de tórax

Descripción de hallazgos:
Árbol traqueo-bronquial principal permeable. Foco de condensación que compromete el lóbulo inferior izquierdo. Leve derrame plural ipsilateral. Pericardio sin alteraciones. Corazón de tamaño normal. Grandes vasos mediastínicos de trayecto y calibre normales. No se observan linfonodos mediastínicos aumentados de tamaño. Esqueleto torácico sin lesiones.

Impresión:
Foco de condensación del lóbulo inferior izquierdo. Leve derrale pleural izquierdo.